Tomografía computada de tórax

Hallazgos:
Válvula aórtica tricúspide, de velos engrosados y severamente calcificados. El score de calcio de la válvula aórtica es de 2643 unidades. Medidas del anillo aórtico: Diámetros: 28 x 24,2 mm. Área: 5,63 cm². Perímetro: 8,71 cm. Distancia anillo - TCI: 14 mm. Distancia anillo - CD: 15,7 mm. Diámetro de la porción sinusal: 38 mm. Altura de los senos de Valsalva: 13 mm. Diámetro de la unión seno tubular: 26 mm. Angulación estimada para mejor proyección de trabajo: Oblicua anterior derecha 15°, caudal 5°. Medidas de la aorta: Segmento Medida (mm) Porción sinusal 38 Unión sino-tubular 26 Aorta ascendente proximal 36 x 35 Aorta ascendente distal 30 x 27 Arco aórtico transverso 29 x 31 Arco aórtico distal 37 x 34 Istmo 21 x 32 Aorta descendente 33 x 32 Aorta infradiafragmática 28 Aorta a la altura del tronco celíaco 22 Aorta a la altura de la arteria mesentérica superior 25 Aorta a la altura de las arterias renales 23 Aorta infrarrenal 25 Accesos vasculares ilio femorales: A derecha. Diámetro mínimo es de 7,5 mm se encuentra en el ostium de la ilíaca común, hay calcificación concéntrica en la ilíaca común proximal y segmento femoral superficial, y tortuosidad leve. A izquierda el diámetro mínimo es 8,4 mm en el segmento ilíaco común, hay calcificación moderada y tortuosidad moderada a severa. No se observa aneurisma de aorta abdominal. Las ramas viscerales de la aorta abdominal son permeables, no hay estenosis significativa de arterias renales. Tronco de la arteria pulmonar de 31 mm de diámetro transverso Ateromatosis aórtica parcialmente calcificada a nivel de los vasos supraaórticos y ramas abdominales de la aorta. Corazón aumentado de tamaño a expensas de las cámaras cardíacas derechas. Clips quirúrgicos de revascularización miocárdica Linfonodos mediastínicos de tamaño normal. linfonodos parcialmente calcificados subcarinales Leve derrame pleural bilateral, de mayor cuantía a derecha, con densidad liquida, sin tabicaciones. No se observa derrame pericárdico. Árbol traqueo-bronquial principal permeable. Leve enfisema paraseptal y centrolobulillar. Quistes pulmonares bilaterales, el de mayor tamaño mide, hasta 15 mm, ubicado en el segmento anterior del lóbulo superior derecho. Finas opacidades reticulares bilaterales, de distribución periférica, sin claro gradiente apico-basal. No se observa panalización. Pequeño nódulo completamente calcificado en el segmento basal anterior de lóbulo inferior izquierdo. No se observa imágenes de condensación ni nódulos de aspecto sospechosos. Asas de alambre de esternotomía. Acuñamiento anterior leve del cuerpo vertebral T12. Moderada espondilosis dorsal media.

Impresión:
Esclerosis cálcica avanzada de la válvula aórtica. Ateromatosis aortoilíaca, accesos vasculares ilíaco femorales de amplitud suficiente, con menor tortuosidad a derecha. Extensas ateromatosis cálcica aórtica. Enfermedad ateromatosa coronaria tratada con revascularización quirúrgica. Signos de hipertensión pulmonar Leve derrame pleural bilateral, mayor a derecha Leve Enfisema paraseptal y centrolobulillar, asociado a discreta fibrosis pulmonar cortical basal.